DESCRIPCIÓN DE HALLAZGOS: Tráquea y bronquios principales permeables. No se observan focos de condensación pulmonar. Nódulo pulmonar sólido de 5 mm en el segmento basal medial del lóbulo inferior derecho (imagen 258). Opacidades bibasales en vidrio esmerilado y retículo subpleural que persiste con el paciente en prono. No se observan bronquiectasias por tracción o banal. Pleura y pericardio sin alteraciones. Grandes vasos mediastínicos de trayecto calibre normales. Corazón de tamaño normal. No se observan linfonodos mediastínicos ni hiliares aumentados de tamaño. Esófago de grosor normal. Incipientes cambios degenerativos de la columna dorsal.
IMPRESIÓN DIAGNÓSTICA: Signos de enfermedad pulmonar intersticial inicial sospechoso de ser secundario a una colagenopatía ¿NSIP?